Hallazgos:
Tubo orotraqueal, con extremo a 2 cm de la carina. Resto de árbol bronquial permeable. Extensos focos de condensaciones e imágenes de relleno alveolar en vidrio esmerilado en segmentos basales de lóbulo superior e inferior derecho y condensaciones atelectásicas en lóbulo inferior izquierdo. Leve derrame pleural bilateral. Cardiomegalia global. No se observa derrame pericárdico. Marcapaso unicameral instalado en la región pectoral izquierda con electrodo a nivel del ápex del ventrículo derecho. Catéter venoso central yugular derecho, con su extremo a nivel de la aurícula derecha. Sonda de alimentación, con su extremo a nivel del fondo gástrico. Calcificaciones coronarias. Ateromatosis aórtica. Esqueleto torácico sin lesiones traumáticas ni infiltrativas evidentes.

Impresión:
Extensa neumonía multifocal de predominio en el campo derecho. Cardiomegalia global.